Tomografía computada de tórax

Hallazgos:
Árbol tráqueo-bronquial principal permeable. Grandes vasos mediastínicos de trayecto y calibre normal. Pulmones bien insuflados, con imágenes multifocales en vidrio esmerilado de predominio peribronquial y de distribución central y periférica, algunas de las cuales presentan condensación con broncograma aéreo. Imagen quística de 6mm en el segmento basal medial del lóbulo inferior derecho. No se observa derrame pleural. No se observa linfonodos mediastínicos aumentados de tamaño. Corazón de tamaño normal.

Impresión diagnóstica:
Los hallazgos descritos a nivel pulmonar son compatibles con proceso inflamatorio-infeccioso, posiblemente viral o por germen atípico.